Informe de TC de tórax
Hallazgos: Esternotomía con sutura de alambre, bien alineada. Leve cantidad de líquido retroesternal, en su espesor se reconoce algunas burbujas de gas, no se observan realce parietal que sugiera organización. Aorta torácica de calibre normal, leve irregularidad postquirúrgica en aorta ascendente distal. Derrame pleural bilateral de leve cuantía, sin evidenciar encapsulamiento ni realce pleural. Corazón de tamaño conservado. No observo adenopatías mediastínicas. Tráquea y grandes bronquios permeables. Pulmones regularmente insuflados con atelectasia pasiva de segmentos basales de los lóbulos inferiores. No observo foco de condensación. Leve enfisema de las partes blandas de la cara anterior del tórax.
Impresión: Leve cantidad de líquido retroesternal, con algunas burbujas de gas en su espesor, que podría estar en el contexto por quirúrgico reciente, eventualmente controlar. Escaso enfisema de las partes blandas de la cara anterior del tórax. Derrame pleural bilateral leve sin evidencia de encapsulamiento actual.